TC de tórax
Hallazgos: Árbol traqueo-bronquial principal permeable, con escasas secreciones en la tráquea. Engrosamiento bronquial difuso. Artefacto movimiento respiratorio que limita la evaluación en bases pulmonares, en este contexto se observan atelectasias subsegmentarias bibasales posteriores y en la língula, identificando una imagen de condensación de aspecto atelectásico del segmento basal posterior del lóbulo inferior derecho. No se observan nódulos pulmonares mayores de 5 mm. Leve enfisema centrolobulillar y paraseptal, de predominio biapical y mayor a derecha, con presencia de bulas de hasta 16mm. Pericardio y superficies pleurales sin alteraciones. Corazón de tamaño normal. Grandes vasos mediastínicos de calibre y trayecto normales. Placas ateromatosas calcificadas en vasos supraaórticos. Linfonodos mediastínicos, los de mayor tamaño paratraqueal derecho y subaórtico de hasta 9 mm. Esqueleto torácico sin lesiones traumáticas ni infiltrativas evidentes.
Impresión: Atelectasias subsegmentarias bibasales y en língula, con un foco de condensación de aspecto atelectásico en el segmento basal posterior derecho. Leve enfisema pulmonar. Leve ateromatosis de vasos supraaórticos.